Descripción de hallazgos: Artefacto de movimiento respiratorio y cardiaco. Examen con adecuado contraste a nivel de arteria pulmonar y ramas segmentarias. No se observan defectos de llene sugerentes de trombos. Arteria pulmonar a nivel de la bifurcación de calibre normal. Cámaras cardiacas de tamaño normal, sin desviación de septo y con relación VD/VI menor a 1. Restantes vasos mediastínicos de trayecto y calibre normales. Árbol tráqueo-bronquial principal permeable. Leve engrosamiento de las paredes bronquiales bilateral, mayor en los lóbulos inferiores. Campos pulmonares sin imágenes de condensación ni nódulos. Opacidad pulmonar adyacente a la ramificación del bronquio basal posterior del LII, de aspecto atelectásico. Atelectasias subsegmentarias bibasales. No se aprecia derrame pleural ni pericárdico. No se observa linfonodos mediastínicos aumentados de tamaño. Nódulo tiroideo hipodenso derecho de 8mm de diámetro mayor. Leve espondilosis dorsal. Distensión vesicular asociada a leve engrosamiento parietal hasta 4 mm, edema perivesicular y a pequeñas imágenes hipodensas endoluminales compatibles con cálculos.
Impresión diagnóstica: Examen sin evidencias de tromboembolismo pulmonar. Signos de colecistitis aguda. Nódulo tiroideo derecho.